Tomografía computada de tórax
Hallazgos: Tráquea y bronquios permeables, de calibre conservado. Enfisema pulmonar de predominio paraseptal con bulas de hasta 3 cm de diámetro. Signos de enfermedad pulmonar intersticial caracterizados por aumento de densidad en vidrio esmerilado, opacidades lineales reticulares subpleurales y bronquiolectasias por tracción, los que se asocian con las áreas de enfisema previamente descritos. No observo evidentes imágenes de panalización. No se observan focos de condensación ni nódulos mayores de 3 mm. Superficies pleurales normales. Grandes vasos de trayecto y calibre conservado. Ateroesclerosis aórtca. Corazón de tamaño normal. Pericardio sin alteraciones. Linfonodos hiliares y mediastínicos de tamaño normal.
Impresión: Enfisema pulmonar de predominio parasepltal con bulas bilaterales. Signos de enfermedad pulmonar intersticial sin características típicas de UIP. Ateroesclerosis aórtica.